Informe de TC de tórax
Descripción de hallazgos: Tráquea proximal con tubo de traqueostomia, se observa de calibre y trayecto habitual, así como sus bronquios principales. Aorta ascendente de calibre y trayecto normal, se observan algunas placas se ateromas calcificados a nivel del cayado, aorta descendente de diámetro conservado, los vasos supraaórticos de disposición y calibre habitual. Se observa catéter venoso central cuyo extremo se ubica a nivel de la vena innominada. Arteria pulmonar con un diámetro máximo de hasta 3 cms. no observándose imágenes sugerentes de trombos en sus ramas principales, corazón de tamaño normal, sin imágenes de derrame pericárdico. Se observa un linfonodo paratraqueal cercano a la carina, de hasta 11 mm, no identificándose otros linfonodos mediastínicos mayores a este tamaño. Ascenso gástrico con imagen adyacente sugerente de colección, de 20 x 35 mms. Aproximadamente, que se inicia a nivel de esófago cervical y se dirige hacia caudal hasta el hiato esofágico. Campos pulmonares impresionan bien expandidos, sin imágenes sugerentes de neumotórax ni derrame pleural. Se observan imágenes de relleno alveolar bibasales, mayores a izquierda. A nivel del hemitórax izquierdo, en planos superficiales, se identifica hematoma, el cual se prolonga desde la región infra-clavicular hasta el ingreso de la ostomia.
Impresión: Condensaciones basales bilaterales de predominio izquierdo. Extenso hematoma de la pared del hemitórax izquierdo. Ascenso gástrico con imagen sugerente de colección liquida adyacente.